Informe de TC de tórax
Hallazgos: Examen técnicamente adecuado, con buena opacificación de la arteria pulmonar y sus ramas. No se observan defectos de llene en el árbol arterial pulmonar compatibles con trombos. Tronco de la arteria pulmonar de 21 mm de diámetro. Cámaras cardiacas de tamaño conservado, con relación VD/VI < 1. Grandes vasos mediastínicos de trayecto normal, con placas ateromatosas calcificadas en el arco aórtico y aorta descendente.. No se observan linfonodos mediastínicos aumentados de tamaño. Superficies pleurales con calcificaciones parietales en ambos ápices, y en relación al segmento superior del lóbulo inferior derecho, donde se identifica un engrosamiento focal pleural con un área calcificada, de 72mm de diámetro transverso, y 7mm de diámetro anteroposterior, y 58mm de diámetro longitudinal. Pericardio sin alteraciones. Árbol traqueo-bronquial principal permeable. Pulmones adecuadamente insuflados, sin imágenes de condensación. Nódulos pulmonares sólidos bilaterales, al menos cinco, destacando nódulo sólido, de bordes irregulares, de 7mm, de densidad de 58UH en este estudio contrastado en el segmento lateral del lóbulo medio. Leve enfisema centrolobulillar bilateral. Atelectasias subsegmentarias bibasales. Esqueleto torácico sin lesiones traumáticas ni infiltrativas evidentes. Hernia de Bochdaleck bilateral. Tiroides disminuida de tamaño, de densidad heterogénea. Lesiones nodulares hipodensas en riñón izquierdo y adyacente al polo superior de este riñón, de hasta 18mm en los segmentos visibles.
Impresión: Examen sin evidencias de tromboembolismo pulmonar. Ateromatosis aortica. Nódulos pulmonares sólidos de naturaleza indeterminada. Engrosamiento focal pleural asociado a placas calcificadas, inespecífico. Los hallazgos descritos en relación a la tiroides y al riñón izquierdo, se sugieren evaluar en forma dirigida.